Tomografía computada de tórax

Hallazgos:
Árbol tráqueo-bronquial principal permeable. No se observa condensaciones. No se observa nódulos sospechosos mayores a 4 mm. Superficies pleurales y pericardio sin alteraciones. Aorta y arteria pulmonar de trayecto y calibre y conservado. No se observa linfonodos mediastínicos aumentados de tamaño. Linfonodo paraaórtico adyacente a la vena pulmonar inferior izquierda, de 7 mm que no ha variado. Remanente tímico en el espacio prevascular sin cambios respecto a estudio previo. Esqueleto torácico sin lesiones traumáticas ni infiltrativas evidentes.

Impresión diagnóstica:
Sin evidencias de diseminación intratorácica.